Informe de TC de tórax
Hallazgos: Traquea y bronquios fuentes permeables. Impactación mucosa de bronquios subsegmentarios en el lóbulo medio y lóbulo superior derecho, asociadas a algunas opacidades centrolobulilares periféricas que pueden representar fenómenos inflamatorios en la vía aérea distal. Persisten algunas opacidades en vidrio esmerilado periféricas en el lóbulo inferior derecho, sin variaciones significativas No se observan focos de condensación. No se observa derrame pleural. Grandes vasos mediastínicos de calibre y trayecto normales. Corazón de tamaño normal. Linfonodos mediastínicos de tamaño normal.
Impresión diagnóstica: Examen sin evidencias de diseminación intratorácica de enfermedad de base. Opacidades en vidrio esmerilado en el lóbulo inferior derecho, inespecíficas, sin cambios significativos. Impactacion mucosa y fenómenos de bronquiolitis en lóbulo medio y superior derecho.